TC de tórax

Antecedentes:
Sospecha de tromboembolismo pulmonar, neumonía en tratamiento, TBC intestinal - peritoneal. Se compara con tomografía de 24 de enero de 2018.

Hallazgos:
Adecuado contraste de la arteria pulmonar y sus ramas principales. No se observa defectos de llene sugerentes de trombos. Tronco arterial pulmonar de calibre normal. Leve dilatación de la aurícula izquierda, relación VD/VI menor de 1. No se observa derrame pericárdico. Persiste moderado derrame pleural bilateral mayor a izquierda, con densidad de agua, sin signos de complicación. Vía aérea principal permeable. Han disminuido de tamaño y densidad significativamente los focos de condensación de lóbulos superiores y lóbulo medio que actualmente corresponden a áreas de vidrio esmerilado. Atelectasia parcial de los lóbulos inferiores. Catéter central derecho con extremo distal en vena cava superior. Sonda enteral avanzada a abdomen. Elevación del hemidiafragma izquierdo. Resto del estudio sin variaciones significativas.

Impresión diagnóstica:
Sin evidencia de tromboembolismo pulmonar. Significativa disminución de tamaño de los focos de condensación bilaterales. Moderado a severo derrame pleural bilateral.